Tomografía computada de tórax
Descripción de hallazgos: Árbol tráqueo-bronquial principal permeable. Grandes vasos mediastínicos de trayecto y calibre normal. Pulmones bien insuflados, sin imágenes de condensación. No se observan nódulos pulmonares sospechosos. Dos pequeños granulomas calcificados derechos. No se observa derrame pleural. No se observa linfonodos mediastínicos aumentados de tamaño. Corazón de tamaño normal. Cambios degenerativos de la columna dorsal. Bocio de predominio izquierdo.
Impresión diagnóstica: Masa tiroidea. Pequeños granulomas calcificados.